Tomografía computada de tórax
Hallazgos: Vía aérea central permeable. No se observa focos de condensación. Extensas opacidades en vidrio esmerilado bilaterales difusas, simétricas, de predominio central. Atelectasias subsegmentarias en los lóbulos inferiores. Opacidades irregulares densas en el lóbulo superior derecho de aspecto residual asociadas a escaso engrosamiento septal focal. Superficies pleurales normales. Corazón de tamaño normal. Pericardio sin alteraciones. Grandes vasos mediastínicos de calibre y trayecto normales. No se observan linfonodos mediastínicos aumentadas de tamaño. Catéter venoso yugular izquierdo con extremo en aurícula derecha.
Impresión diagnóstica: Opacidades en vidrio esmerilado bilaterales, inespecíficas. Pudieran ser de origen inflamatorio - infeccioso y menos probablemente hemorragia alveolar o edema.